HALLAZGOS:
Examen técnicamente limitado por artefacto de movimiento. En éstas condiciones: Árbol traqueo-bronquial principal permeable, con disminución de calibre del bronquio principal derecho, que su aspecto posterior aparece improntado y desplazado por una masa ubicada en el lóbulo inferior derecho, de bordes espiculados que mide 35 x 47 X 45 mm en sus ejes principales transverso, anteroposterior y cefalocaudal, sin que sea posible distinguir un claro plano de clivaje. Engrosamiento pleuroparenquimatoso más evidente en el lóbulo superior derecho, asociado a áreas de de la atenuación en vidrio esmerilado. Atelectasias subsegmentarias bibasales. Moderado enfisema pulmonar de predominio centrolobulillar y más evidente en los lóbulos superiores. Mínimo derrame pleural bilateral. Corazón de tamaño normal. Pericardio sin alteraciones. Elongación y ateromatosis de la aorta torácica, con placas calcificadas que se extiende a los vasos supraaórticos. Adenopatías mediastínicas, particularmente la ventana aortopulmonar, pretraqueales derechas e hiliares derechas que alcanzan hasta 18 mm. Cambios degenerativos multisegmentarios de esqueleto torácico. Sin evidencia de lesiones destructivas.

IMPRESIÓN:
Masa pulmonar de aspecto neoplásico del lóbulo inferior derecho, con compresión parcial del bronquio principal . Moderado enfisema pulmonar de predominio centrolobulillar. Ateromatosis cálcica de la aorta y vasos supraaórticos. Opacidad mal definida en el segmato posterior del LSD que puede corresponder como primera probabilidad a un foco de condensación siendo menos probable compromiso linfangítico